Descripción de hallazgos: Vía aérea principal permeable. Traqueocele posterolateral derecho de 9 mm. Atelectasias subsegmentarias asociadas a bronquiectasias varicosas en segmento superior del LII y língular inferior. Pequeñas cilíndricas aisladas en lóbulos inferiores y LSD. Focos parcheados en vidrio esmerilado asociado pequeñas condensaciones, de distribución periférica y peribroncovascular, que comprometen todos los lóbulos pulmonares de predominio medio-basal, abarcando aproximadamente un 20-30% del parénquima pulmonar. Pequeños nódulos centrolobulillares en lóbulos superiores, mayor a izquierda, algunos sugerentes de tapones mucosos. Enfisema paraseptal leve y trazas de centroacinar. No se observa nódulos sospechosos evidentes. Superficies pleurales y pericardio sin alteraciones. Corazón de tamaño normal. Grandes vasos mediastínicos permeables y de calibre normal. Placas de ateroma aórticas y en origen de subclavia izquierda. Adenopatías paratraqueales, subcarinales e hiliares de hasta 13 mm. No se observa lesiones óseas de aspecto agresivo.
Impresión: Neumonía multifocal concordante con antecedente. Adenopatías mediastínicas e hiliares posiblemente reactivas. Atelectasias subsegmentarias y bronquiectasias varicosas en LII y língula, de aspecto secuelar. Leve enfisema pulmonar. Ateromatosis aórtica y supraaórtica.